Informe de TC de tórax

Descripción de hallazgos:
Árbol traqueo bronquial principal permeable. Sin imágenes de condensación ni nódulos pulmonares. Superficies pleural y pericárdica sin alteraciones. Corazón de tamaño normal. Grandes vasos mediastínicos de calibre y trayecto normales. No se observa linfonodos mediastínicos aumentados de tamaño. Esqueleto torácico sin lesiones infiltrativas evidentes. Catéter venoso derecho con extremo distal en vena cava superior. Reservorio de quimioterapia en región pectoral izquierda con catéter izquierdo en tronco venoso innominado.

Impresión:
Examen sin hallazgos patológicos.